Hallazgos:
Tráquea y bronquios principales permeables y de calibre normal. Acumulo de secreciones en bronquio intermedio. Aumento de grosor de las paredes bronquiales e impactación mucosa de algunos bronquios subsegmentarios en los lóbulos inferiores. En el lóbulo inferior izquierdo se observa un nódulo calcificado en relación a la pleura de aproximadamente 8 mm. de diámetro máximo. Pequeño nodulo pulmonar calcificado en el lobulo inferior izquierdo En el segmento lingular inferior del lóbulo superior izquierdo se observa pequeño foco de condensación lobulillar. Tenues focos de atenuación en vidrio esmerilado en ambos lóbulos superiores y lóbulos inferiores. No se observa derrame pleural. Grandes vasos de calibre y trayecto normal. La aorta ascendente mide 35 mm. y la descendente 26 mm. El tronco de la arteria pulmonar mide 25 mm. Corazón de tamaño normal. Pericardio sin alteraciones. Gruesas calcificaciones en pared de aorta ascendente arco y descendente. Se observa algunos linfonodos mediastínicos aumentados de tamaño, el mayor de ellos a nivel precarinal, midiendo aproximadamente 10 mm. de diámetro.

Impresión:
Sin evidencias de nódulo pulmonar sospechoso. Las opacidades pulmonares descritas pueden ser de origen inflamatorio infeccioso.